Tomografía computada de tórax

Hallazgos:
Árbol traqueo-bronquial principal permeable. Pulmones adecuadamente insuflados, sin imágenes de condensación. En el segmento lingular se observa pequeño nódulo sólido de 2 mm, sin cambios. Persiste escaso enfisema centrolobulillar en el LSI. Bandas atelectásicas subsegmentarias bibasales. Superficies pleurales y pericardio sin alteraciones. Corazón de tamaño normal. Grandes vasos mediastínicos de trayecto y calibre normales. En el presente control con medio de contraste se aprecia ingreso de este por la vena subclavia izquierda, el cual después se dirige hacia inferior por venas subcutáneas e intercostales hasta el sistema acigos. Se observan signos de trombosis crónica de la vena yugular interna derecha, tronco braquiocefálico derecho y vena cava superior. No se observan linfonodos mediastínicos aumentados de tamaño. Esqueleto torácico sin lesiones. Tiroides aumentada de tamaño, mide hasta 26 mm en su diámetro anteroporsterior. Reservorio de quimioterapia en pared torácica izquierda con su extremo distal en vena cava superior.

Impresión:
Examen sin evidencia de diseminación secundaria intratorácica. Finas bandas atelectásicas bibasales. Trombosis crónica de vena yugular interna, tronco braquiocefálico derechos y cava superior.